Hallazgos: Árbol traqueo-bronquial principal permeable. Pulmones adecuadamente insuflados, con pequeñas imágenes quísticas bibasales, menores de 9mm. Algunas bronquiectasias cilíndricas bilaterales y escasa cantidad de opacidades reticulares en la periferia del lóbulo medio. Opacidad de base pleural en el segmento basal posterior derecho, posiblemente secundaria a infarto antiguo. Corazón de tamaño normal. Grandes vasos mediastínicos de trayecto y calibre normales. Pequeñas placas ateromatosas calcificadas en arco aórtico. El tronco de la arteria pulmonar mide 29mm. No se observan linfonodos mediastínicos aumentados de tamaño. Esqueleto torácico sin lesiones de aspecto agresivo.
Impresión diagnóstica: Las alteraciones descritas son compatibles con compromiso secundario a Sjogren (bronquiectasias, quistes pulmonares, reticulo intralobulillar periferico). Ateromatosis aórtica leve.